Informe de TC de tórax

Hallazgos:
Árbol traqueo-bronquial principal permeable. No se observa imágenes de condensación. Múltiples nódulos pulmonares sólidos bilaterales de distribución al azar, destacando a derecha, en el segmento basal posterior, un nódulo de 21 mm. (Imagen 154). A izquierda, se observa en el segmento superior de LII, nódulo de 15 mm (imagen 135). Superficies pleurales y pericardio sin alteraciones. Corazón de tamaño normal. Grandes vasos mediastínicos de calibre y trayecto normales. Adenopatía hiliar izquierda de 13 mm. No se observa linfonodos mediastínicos aumentados de tamaño. Pequeña imagen esclerótica en el cuerpo vertebral de T9, inespecífica. Resto de esqueleto torácico sin lesiones traumáticas ni infiltrativas evidentes.

Impresión:
Múltiples nódulos pulmonares bilaterales y adenopatía hiliar izquierda compatibles con metástasis de primario conocido.